Tomografía computada de tórax

Hallazgos:
Árbol traqueo-bronquial principal permeable. No se observa focos de condensación y nódulos de morfología sospechosa. Trazas de enfisema centrolobulillar. Atelectasia subsegmentaria basales bilaterales y lingular inferior. Pleura y pericardio sin alteraciones. Corazón de tamaño normal. El tronco de la arteria pulmonar mide 22 mm. Grandes vasos mediastinicos de calibre habitual. Ateromatosis aortica cálcica y en troncos supraaórticos. No se observan linfonodos mediastínicos mayores de 10 mm. Linfonodos axilares bilaterales levemente aumentados de tamaño hasta 20 mm, aunque de morfología conservada. No se observa lesiones óseas traumáticas ni destructivas. Cambios degenerativos dorsolumbares. IMPPRESION: Adenopatías axilares, inespecíficas. Ateromatosis aortica.